Informe de TC de tórax
Hallazgos: Examen técnicamente adecuado, con buena opacificación de la arteria pulmonar y sus ramas. Se identifican múltiples defectos de llene central en el árbol arterial pulmonar para las ramas segmentarias y subsegmentarias de ambos lóbulos inferiores y língula, compatibles con trombos. Tronco de la arteria pulmonar de 26 mm de diámetro. Cámaras cardiacas de tamaño conservado, con relación VD/VI < 1. Grandes vasos mediastínicos sin alteraciones. No se observan linfonodos mediastínicos aumentados de tamaño. Superficies pleurales y pericardio sin alteraciones. Árbol traqueo-bronquial principal permeable. Pulmones adecuadamente insuflados. Se observan focos de vidrio esmerilado periférico posteriores y focos de condensación cuneiformes en ambos lóbulos inferiores y en língula. Esqueleto torácico sin lesiones de aspecto agresivo.
Impresión diagnóstica: Tromboembolismo pulmonar agudo que compromete las ramas segmentarias y subsegmentarias de ambos lóbulos inferiores y língula, asociado a focos de relleno alveolar cuneiformes periféricos, que pueden corresponder a áreas de infarto pulmonar.